Hallazgos: Árbol traqueo bronquial principal permeable. Opacidades de relleno alveolar y en vidrio esmerilado en ambos lobulos inferiores, lóbulo superior izquierdo y língula, asociado a engrosamiento bronquial principalmente en segmentos basales. Nódulo calcificado del segmento basal posterior del lóbulo inferior izquierdo de 4 mm. Atelectasias subsegmentarias basales izquierdas. Superficies pleurales y pericárdicas sin alteraciones. Corazón de tamaño aumentado. Grandes vasos mediastínicos de calibre y trayecto conservado. Placas de ateroma calcificado aórticas. Arteria pulmonar mide 27 mm. Ganglios linfáticos de hasta 7 mm en región paratraqueal inferior derecha paraaórticas y subaórticas. Esqueleto torácico sin lesiones destructivas. Tiroides de aspecto nodular. Las imágenes a través abdomen superior muestra un nódulo exofítico el polo superior del riñón derecho, de aproximadamente 20 mm, con densidad de 40 UH.
Impresión: Múltiples focos de relleno alveolar, compatible con focos neumónicos. Atelectasias subsegmentarias izquierdas. Ateromatosis aórtica. Nódulo del riñón derecho que se sugiere caracterizar Dirigidamente.